Hallazgos: Se observa desfibrilador automático implantable, con extremos distales de los electrodos localizados en aurícula derecha, ventrículo derecho y pared del ventrículo izquierdo a través de vena marginal del seno coronario. Árbol traqueo bronquial permeable. Derrame pleural de moderada cuantía a derecha, encapsulado y tabicado con material denso en su interior y pleura engrosada. Condensación periférica en el lóbulo inferior derecho y en menor medida en lóbulo medio, posiblemente por atelectasia pasiva secundario al derrame. Bandas parenquimatosas lineales en lobulo medio y lobulo inferior derecho. Dos nódulos pulmonares de 2 mm de diámetro en el segmento apical del lóbulo superior derecho. Dos nódulos pulmonares de 2 mm de diámetro en el segmento anterior del lóbulo superior izquierdo. Un nódulo de 2 mm en el segmento lingular inferior. Un nódulo de 3 mm en el segmento basal lateral del lóbulo inferior izquierdo. En relación a tomografía computada de tórax previa, han desaparecido los focos de condensación nodulares del lóbulo superior derecho. Placas pleurales calcificadas a nivel de la pared lateral en la porción más inferior del hemitórax izquierdo. Ateromatosis calcificada a nivel del arco aórtico y sus principales ramas al igual que en aorta descendente. Linfonodos mediastínicos paratraqueales sin variaciones, salvo uno paratraqueal superior derecho que ha aumentado a 10 mm de diámetro. Corazón aumentado de tamaño, con dilatación sacular de la pared posterior del ventrículo izquierdo con calcificaciones a este nivel. Calcificaciones de arterias coronarias.
Impresión: Derrame pleural derecho encapsulado de moderada cuantía, con material denso, asociado a engrosamiento pleural. Atelectasia pasiva del pulmón derecho, principalmente del lóbulo inferior derecho y lóbulo medio Pequeños nódulos pulmonares de características indeterminadas. Placa pleurales calcificadas a izquierda. Si no existe antecedente de hemotórax o empiema antiguo, considerar la posibilidad de enfermedad pleural relacionada al asbesto. Ateromatosis cálcica de la aorta y tronco supraaórticos. Aneurisma o pseudoaneurisma de la pared posterior del ventrículo izquierdo, con calcificaciones parietales.